TC DE TÓRAX

HALLAZGOS:
Vía aérea principal permeable. No se observa focos de condensación. Enfisema centrolobulillar y paraseptal de predominio en lóbulos superiores. Atelectasia parcial de lóbulo medio y língula. Patrón de atenuación en mosaico pulmonar bilateral, con áreas de atrapamiento aéreo adquisiciones en espiración. Dos pequeños nódulos pulmonares de 4 mm en el segmento lateral del lóbulo medio (imagen 69). Nódulo sólido de 4 mm en el segmento basal posterior del lóbulo inferior izquierdo (imagen 111). Nódulo de 5 mm en segmento anterior de lóbulo superior izquierdo (imagen 57). Otros pequeños nódulos menores de 4 mm bilaterales. No se observa derrame pleural. Grandes vasos mediastínicos permeables sin calibre conservado, con placas de ateroma parcialmente calcificadas aórticas, destacando placas hipodensas de superficie irregular en aorta descendente. Corazón de tamaño normal. Calcificaciones coronarias. Linfonodos mediastínicos de tamaño normal. Glándula tiroides pequeña. Esqueleto torácico sin lesiones destructivas.

IMPRESIÓN:
Hallazgos compatibles con bronquiolitis constrictiva. Enfisema pulmonar. Nódulos pulmonares bilaterales de naturaleza indeterminada. Atelectasia parcial del lóbulo medio y língula. Ateromatosis aortocoronaria.